TC de tórax

Hallazgos:
Tráquea y bronquios principales. Engrosamiento difuso de las paredes bronquiales y bronquiolectasias focales en el segmento anterior del lóbulo superior izquierdo. No se observa focos de condensación. Nódulos calcificados de 2 mm bilaterales, benignos. No se observa nódulos sospechosos. Enfisema pulmonar de predominio centrolobulillar moderado. No se observa engrosamiento ni derrame pleural. Linfonodos mediastínicos menores de 10 mm. Linfonodos axilares izquierdos prominentes hasta 12 mm. Grandes vasos mediastínicos de calibre conservado. Ateromatosis cálcica del cayado y aorta descendente. Corazón de tamaño normal. Ateromatosis coronaria izquierda. No se observa derrame pericárdico. Esqueleto torácico sin lesiones infiltrativas. Espondilosis dorsal. Aumento difuso de tamaño de la glándula tiroides, con un nódulo posterior derecho hipodenso de 12 mm.

Impresión diagnóstica:
Enfisema pulmonar moderado. Ateromatosis aórtica y coronaria. Bocio y nódulo tiroideo derecho.